INFORME DE TC DE TÓRAX
DESCRIPCIÓN DE HALLAZGOS: Tubo endotraqueal a 29 mm de la carina. Sonda nasogástrica con extremo distal a nivel del antro. Pulmones moderadamente insuflados, con atelectasia completa del lóbulo medio, y atelectasias pasivas basales posteriores bilaterales. Opacidades en vidrio esmerilado perihiliares bilaterales con vasos sanguíneos de calibre conservado. Moderado derrame pleural bilateral. Aumento de tamaño cardiaco. Aorta elongada, con presencia de placas ateromatosas calcificadas. Calcificaciones parietales de arterias coronarias. Catéter venoso central transyugular derecho, con extremo distal en vena cava superior. Grandes vasos mediastínicos de trayecto y calibre normales. No se observan linfonodos mediastínicos aumentados de tamaño. En el espesor del tejido celular subcutáneo, en el aspecto antero-lateral de la pared torácica izquierda, entre ambos músculos pectorales, se observa aumento de densidad, que puede corresponder a líquido laminar o engrosamiento tisular, el cual se extiende desde el tercio medio del hemitórax derecho hasta la axila ipsilateral. Riñones poliquísticos bilaterales, algunos con contenido denso. Múltiples a nivel hepático.
IMPRESIÓN: Moderado derrame pleural bilateral. Atelectasia de lóbulo medio y basales posteriores bilaterales. Opacidades perihiliares en vidrio esmerilado inespecíficas. Aumento de densidad del tejido celular subcutáneo en relación a la pared torácica a izquierda, que puede corresponder a líquido o engrosamiento tisular. Cardiomegalia. Ateromatosis cálcica de la aorta y arterias coronarias. Riñones poliquísticos bilaterales, algunos con contenido denso. Múltiples quistes a nivel hepático.